HALLAZGOS: Adecuada opacificación de arteria pulmonar y sus ramas principales, identificando extensos defectos de llene parcial compatibles con tromboembolismo pulmonar y que se originan desde la bifurcación del tronco de la arteria pulmonar extendiéndose hacia ramas para los lóbulos superior derecho, lóbulo medio y ambos lóbulos inferiores, y posteriormente hacia algunas ramas segmentarias y subsegmentarias del lóbulo superior derecho y de ambos lóbulos inferiores. Corazón de tamaño conservado, con adecuada relación de las cámaras ventriculares (VD / VI menor de 1). Tronco de la arteria pulmonar de calibre conservado, mide 28 mm. Aorta torácica de calibre normal, sin alteraciones parietales significativas. Como variante anatómica la arteria vertebral izquierda nace desde el arco aórtico. Pericardio fino, sin derrame. No se aprecia derrame pleural. Vía aérea central principal permeable. Foco de condensación en la periferia de la base pulmonar izquierda. No identifico nódulos pulmonares sospechosos mayores de 3 mm. Nódulo con patrón de calcificación benigna en el lóbulo superior derecho. Bandas atelectásicas basales derechas y una banda subpleural inespecífica en lóbulo medio. Linfonodos hiliares y mediastínicos de tamaño normal. Algunos linfonodos axilares izquierdos prominentes que miden hasta 15 mm en su diámetro axial menor, con hilio graso conservado. Esqueleto torácico sin lesiones agresivas evidentes. Leve ginecomastia bilateral.
IMPRESIÓN DIAGNÓSTICA: Tromboembolismo pulmonar agudo de ramas principales, lobares y segmentarias bilaterales, con alta carga embólica y sin signos tomográficos de sobrecarga ventricular derecha. Foco de condensación basal izquierdo, que se sugiere controlar su evolución. Adenopatías axilares izquierdas, inespecíficas. Ginecomastia bilateral leve.